HALLAZGOS:
Tráquea permeable. Linfonodos mediastínicos aumentados de tamaño pre vasculares, paratraqueales, aorto pulmonares, retro crurales y sub carinales , algunos de centro hipodenso. Conglomerado de adenopatías hiliares bilaterales, rodeando los bronquios principales, con irregularidad y pérdida de calibre del bronquio fuente izquierdo y bronquio para el lóbulo inferior ipsi lateral ¿comprensión extrínseca? ¿infiltración?. El resto de las estructuras bronquiales segmentarias y subsegmentarias visibles sin alteraciones. No se observan imágenes de condensación. Algunas áreas en vidrio esmerilado bi basales posiblemente por hipoventilación. Enfisema paraseptal y centro lobulillar. Se observan 7 nódulos pulmonares la mayoría ubicados en ambas bases y uno ubicado en el lóbulo superior derecho, el de mayor tamaño se ubica en segmento basal posterior derecho y mide 9 mm, algunos de estos se encuentran adosados a la superficie pleural. Grandes vasos mediastínicos de trayecto y calibre normales. Leve ateromatosis parcialmente calcificada aórtica y de vasos coronarios. Corazón aumentado de tamaño. Presencia de stent en arteria coronaria. No se observa derrame pericárdico. No se observa derrame pleural. Discontinuidad del primer y último alambre de esternotomía. No se observan alteraciones del esqueleto óseo.

IMPRESIÓN:
Adenopatías hiliares y mediastinicas bilaterales. Plantean el diagnóstico diferencial de desorden linfoproliferativo. y menos probablemente Sarcoidosis . Nodulos pulmonares bilaterales de naturaleza indeterminada. Enfisema pulmonar. Cardiomegalia con enfermedad ateromatosa aorto coronaria.